Informe de TC de tórax
Hallazgos: Al comparar con estudio anterior ha regresado en gran parte el hematoma visible en la pared del esófago, persistiendo un engrosamiento difuso. No se observan alteraciones de tejido adiposo en el mediastino. Grandes vasos de configuración y calibre conservado. No se observan focos de condensación.
Impresión diagnóstica: Regresión del hematoma de pared esofágica.